DESCRIPCIÓN DE HALLAZGOS:
Adecuado contraste de arteria pulmonar y ramas principales. No se observa defectos de llene sugerentes de trombos de tipo agudo ni crónico hasta ramas segmentarias. Aumento de calibre del tronco de la arteria pulmonar y de las ramas arteriales pulmonares lobares y segmentarias, a nivel del tronco mide aproximadamente 43 mm. Corazón aumentado de tamaño, con marcada dilatación de las cavidades derechas. Linfonodos mediastínicos paratraqueales inferiores izquierdos de hasta 12 mm. Aorta torácica permeable y de calibre conservado. Vía aérea principal permeable. Disminución de volumen pulmonar izquierdo. No se observa imágenes de condensación. Patrón de atenuación en mosaico pulmonar bilateral. Leve engrosamiento septal y del intersticio axial bilateral. Nódulo pulmonar de 3 mm en el segmento posterior del lóbulo superior derecho. No se observa derrame pleural ni neumotórax. Hernia diafragmática posterior izquierda con contenido adiposo. Pequeña hernia hiatal por deslizamiento. Leve aumento de tamaño de la glándula tiroides con imágenes nodulares hipodensas y calcificaciones. Imagen focal hepática hipodensa en segmento VI, de 10 mm. Colelitiasis.

IMPRESIÓN:
Examen sin evidencias de tromboembolismo pulmonar hasta ramas segmentarias. Signos de hipertensión pulmonar. Cardiomegalia con dilatación de cavidades derechas. Nódulo pulmonar derecho de naturaleza indeterminada. Bocio nodular.